TC de tórax

Descripción de hallazgos:
Vía aérea principal permeable, con algunas secreciones en el lumen de la tráquea y bronquio fuente izquierdo. No se observa focos de condensación ni nódulos pulmonares sospechosos. Tenue vidrio esmerilado difuso bilateral asociado a discreto engrosamiento septal. Mínimo enfisema centrolobulillar. Atelectasia bibasales. Derrame pleural laminar derecho y leve a izquierda. El tronco arteria pulmonar mide 33 mm. Restantes vasos del mediastino de calibre conservado, con calcificaciones parietales aórticas y de troncos supraaórticos. Calcificaciones gruesas en planos valvulares aórtico y mitral. Calcificaciones coronarias. Derrame pericárdico moderado, con un bolsillo de aproximadamente 17 milímetros de espesor. Linfonodos mediastínicos de tamaño normal. Discreto aumento de densidad del tejido adiposo subcutáneo de la pared torácica, compatible con edema. Colección líquida bien delimitada de aproximadamente 43 mm en el plano adiposo subcutáneo del brazo proximal derecho, en relación a catéter endovascular, sin alteraciones del tejido circundante. Secuelas de fracturas costales posteriores bilaterales y aparente secuela traumática escapular derecha. Leve disminución de altura de algunos cuerpos vertebrales dorsales medios.

Impresión:
Derrame pleural bilateral. Moderado derrame pericárdico. Algunos signos de edema intersticial. Aumento de calibre del tronco de la arteria pulmonar. Ateromatosis aortocoronaria y de troncos supraaórticos. Colección líquida subcutánea en brazo derecho proximal.